Hallazgos:
Examen técnicamente adecuado, con buena opacificación de la arteria pulmonar y sus ramas. No se observan defectos de llene en el árbol arterial pulmonar compatibles con trombos. Tronco de la arteria pulmonar de 22 mm de diámetro. Cámaras cardiacas de tamaño conservado, con relación VD/VI < 1. Grandes vasos mediastínicos sin alteraciones. No se observan linfonodos mediastínicos aumentados de tamaño. Superficies pleurales y pericardio sin alteraciones. Árbol traqueo-bronquial principal permeable. Pulmones adecuadamente insuflados, sin imágenes de condensación ni nódulos. Imagen aerea de morfologia ovalada de 3 cm en espacio pleural derecho a nivel del lobulo medio que puede corresponder a una bula o un Mínimo neumotórax derecho encapsulado. Esqueleto torácico sin lesiones.

Impresión diagnóstica:
Examen sin evidencias de tromboembolismo pulmonar. Imagen aerea de morfologia ovalada en el espacio pleural derecho a nivel del lobulo medio que puede corresponder a mínimo neumotórax derecho encapsulado a una bula.